Hallazgos: Tráquea y bronquios fuentes permeables, con algunas secreciones en el lumen de tráquea y bronquio fuente izquierdo. No se observa focos de condensación. Atelectasias subsegmentarias en lóbulos inferiores. Leve enfisema paraseptal y centrolobulillar bilateral. No se observa derrame pleural. Grandes vasos mediastínicos de calibre conservado, con algunas placas de ateromas parietales aórticas a nivel de la raíz. Corazón de tamaño conservado. Calcificaciones en arterias coronarias. Linfonodos mediastínicos de tamaño normal.
Impresión diagnóstica: Leve enfisema pulmonar. Ateromatosis cálcica aórtica leve. Ateromatosis de arterias coronarias.